Informe de TC de tórax

Hallazgos:
Tráquea y bronquios principales permeables. No se observan imágenes de condensación. Numerosos opacidades nodulares pulmonares, de distribución predominante subpleural, algunos de morfología lobulada, las de mayor tamaño de 8 mm en el segmento superior del lóbulo inferior derecho y de 9 mm en el segmento basal posterior del lóbulo inferior izquierdo. También se identifica una opacidad nodular subpleural en lóbulo medio de 16 mm (imagen 178). Algunos pequeños nódulos presentan centro lúcido (broncocéntricos), p.ej. algunos nódulos del lóbulo inferior derecho (imágenes 150, 194 y 218) y en el lóbulo inferior izquierdo (imágenes 181y 188). Comparativamente los nódulos que previamente eran de mayor tamaño, en control actual han disminuido, a modo de ejemplo la opacidad nodular subpleural del lóbulo medio mide 16 mm (imagen 178, antes de 22mm), nódulo subpleural del segmento superior del lóbulo inferior izquierdo mide 5 mm (imagen 168, antes de 8 mm), nódulo subpleural del segmento basal posterior izquierdo de 8 mm (imagen 147, antes de 12 mm). No han aparecido nuevos nódulos mayores de 5 mm, sólo se han hecho algo más evidentes o de discreto mayor tamaño algunos de los pequeños nódulos visualizados en estudio previo. Grandes vasos mediastínicos de calibre y trayecto conservados. Pequeña placa calcificada en origen de arteria subclavia izquierda. Corazón de tamaño normal. No se observan linfonodos mediastínicos mayores de 10 mm. Ganglios hiliares izquierdos aumentados de tamaño que estaban presente en estudios anteriores. Esqueleto torácico sin lesiones infiltrativas ni destructivas evidentes. Cambios degenerativos en columna dorsal.

Impresión:
Control de nódulos pulmonares de distribución predominante subpleural, si bien en su mayoría muestran disminución de tamaño respecto a estudio previo, otros también presentan discreto incremento. La evolución dado su comportamiento plantea considerar variedad nodular de una neumonia organizada, vasculitis, infección atípica. Una embolía o enfermedad neoplásica parece menos probable.